Tomografía computada de tórax

Descripción de hallazgos:
Árbol traqueo-bronquial principal permeable. No se observa foco de condensación ni han aparecido nódulos pulmonares. No se identifica derrame pleural ni pericárdico. Corazón de tamaño normal. Grandes vasos mediastínicos de calibre conservado. No se observan linfonodos mediastínicos mayores de 10 mm. Esqueleto torácico sin lesiones óseas destructivas. Cambios degenerativos en la columna dorsal.

Impresión:
Examen sin evidencia de diseminación torácica.